TOMOGRAFÍA COMPUTADA DE TÓRAX

HALLAZGOS:
Árbol tráqueo-bronquial principal permeable. Grandes vasos mediastínicos de trayecto y calibre normal. Pulmones bien insuflados, sin imágenes de condensación. Nódulo de 3 mm. en el segmento posterior del LSD. Nódulo poligonal de 4,5 mm en el segmento anterior del LSI. Nódulo de 2,5 mm. en el segmento superior del LII. No se observa derrame pleural. No se observa linfonodos mediastínicos aumentados de tamaño. Corazón de tamaño normal.

IMPRESIÓN:
Diminutos nódulos pulmonares bilaterales, de naturaleza indeterminada.